Tomografía computada de tórax

Descripción de hallazgos:
Árbol traqueo-bronquial principal permeable. Leve derrame pleural izquierdo sin signos de loculación, subyacente al cual se identifica una atelectasia pasiva de los segmentos basales del LII. Opacidad lineal de aspecto cicatricial basal derecha. No se identifican nódulos sospechosos. Pericardio sin alteraciones. Ascenso diafragmático izquierdo. Gruesas calcificaciones del anillo mitral asociadas a aumento de tamaño de la aurícula izquierda. Ateromatosis cálcica aórtica y coronaria. Grandes vasos mediastínicos de trayecto y calibre normales. No se observan linfonodos mediastínicos aumentados de tamaño. Cambios degenerativos de la columna dorsal. Múltiples fracturas costales bilaterales con signos de consolidación en evolución. Fractura por aplastamiento de T6 a T9.

Impresión:
Leve derrame pleural izquierdo. Ateromatosis aórtica y coronaria. Cardiomegalia con signos de crecimiento auricular izquierdo.